Tomografía computada de tórax

Descripción de hallazgos:
Examen con buena opacificación de la arteria pulmonar y sus ramas, con artefacto de movimiento. No se observan defectos de llene en el árbol arterial pulmonar compatibles con trombos. Tronco de la arteria pulmonar de 25 mm de diámetro. Cámaras cardiacas de tamaño conservado, con relación VD/VI < 1. Grandes vasos mediastínicos sin alteraciones. No se observan linfonodos mediastínicos aumentados de tamaño. Superficies pleurales y pericardio sin alteraciones. Árbol traqueo-bronquial principal permeable. Pulmones hipoinsuflados, sin imágenes de condensación ni nódulos sospechosos. Bandas atelectásicas bibasales. Esqueleto torácico sin lesiones traumáticas. Tiroides aumentada de tamaño. Sonda enteral avanzada a estómago.

Impresión:
Examen sin evidencias de tromboembolismo pulmonar. Bocio difuso.